TC de tórax
Hallazgos: Árbol traqueobronquial principal permeable. Pulmones sin imágenes de condensación. Nódulos en el segmento ápicoposterior del LSI de 4 mm (imagen 53) y de 4 mm en el segmento basal lateral de LII (imagen 190), sin cambios significativos. No han aparecido nuevos nódulos. Superficies pleurales y pericardio sin alteraciones. Corazón de tamaño normal. Grandes vasos mediastínicos de trayecto normal, pequeñas placas de ateroma cálcico aórtico y en vasos supraorticos. Disminución de calibre de las venas yugular interna y braquiocefálica izquierdas. Ya no se visualiza la adenopatía cervical izquierda. Reservorio de quimioterapia en pared torácica derecha y catéter venoso izquierdo, ambos con extremo distal en vena cava superior, sin cambios. No se observa linfonodos mediastínicos mayores de 10 mm. Nódulo tiroideo izquierdo sin cambios.
Impresión diagnóstica: Nódulos pulmonares con comportamiento benigno (estables desde el año 2012)